Informe de TC de tórax

Hallazgos:
Examen limitado por artefacto de movimiento del paciente. Arbol tráqueo-bronquial principal permeable. Borde posterior de la tráquea de bordes convexos, lo que sugiere hipoinsuflación. Ascenso del hemidiafragma derecha. Condensación atelectásica del lóbulo medio e inferior derecho. En el segmento anterior del lóbulo superior izquierdo se identifica un foco de condensación periférico aislado. Derrame pleural derecho de moderada cuantía, mayor que en estudio anterior, sin signos de tabicación. Corazón de tamaño en límite normal alto. Tronco de la arteria pulmonar aumentado de tamaño, mide 31 mm. No se observa linfonodos mediastínicos aumentados de tamaño. Incidentalmente en el cuerpo vertebral de D9 se identifica una lesión hipodensa, con aumento de la trabeculación.

Impresión:
Moderado derrame pleural derecho, asociado a condensación atelectásica del lóbulo medio e inferior derecho. Foco de condensación en el segmento anterior del lóbulo superior izquierdo, inespecífico, que puede ser de origen inflamatorio. Leve dilatación del tronco de la arteria pulmonar.